Informe de TC de tórax
Hallazgos: Árbol tráqueo-bronquial principal permeable. Pulmones adecuadamente insuflados, sin imágenes de condensación ni nódulos sospechosos. Se han resuelto las opacidades en vidrio esmerilado y una opacidad nodular inferior derecha. Superficies pleurales y pericardio sin alteraciones. Corazón de tamaño normal. Grandes vasos mediastínicos de trayecto y calibre normales. No se observan linfonodos mediastínicos aumentados de tamaño. Esqueleto torácico sin lesiones traumáticas ni infiltrativas evidentes. Incidentalmente, se observa nódulo tiroideo derecho, de menor tamaño respecto a examen previo, mide 3 mm.
Impresión: Resolución de los cambios aspecto inflamatorio a derecha. Resto del estudio sin variaciones.